TC DE TÓRAX

HALLAZGOS:
Tráquea y bronquios principales permeables. Pequeños traqueoceles en la pared posterior y subcarinales. Disminución del volumen pulmonar. Extenso retículo intralobulillar y engrosamiento septal con compromiso marcadamente predominante en ambos lóbulos inferiores asociado bronquiectasias-bronquiolectasias por tracción y panalización exuberante. En general este patrón se mantiene relativamente estable en extensión, pero muestra discreta mayor panalización al comparar con estudio del 2016.. No se observan nódulos mayores a 4 mm. Opacidades focales en vidrio esmerilado en ambos lóbulos superiores, mayores a derecha, asociadas a bronquiolectasias por tracción, que no han variado significativamente. No se observa imágenes de condensación. Pericardio sin alteraciones. No se observa derrame pleural. Corazón de tamaño normal. Calcificaciones coronarias. Marcada dilatación del tronco de la arteria pulmonar que mide hasta 42 mm. Aorta torácica de calibre normal, con mínimas placas calcificadas. Adenopatías mediastínicas paratraqueales e hiliares bilaterales, sin cambios significativos. Esqueleto torácico sin lesiones traumáticas ni infiltrativas evidentes. Severa dilatación esofágica sin cambios.

IMPRESIÓN DIAGNÓSTICA:
Enfermedad pulmonar difusa fibrosante, secundaria a colagenopatía, de similar extensión y mínima mayor panalización. Dilatación del tronco de la arteria pulmonar, lo que puede traducir hipertensión pulmonar. Ateromatosis aortocoronaria.